Tomografía computada de tórax
Hallazgos: Engrosamiento neoplásico de esófago distal, con prótesis in situ, no muestra variaciones significativa respecto a control previo. Tampoco observo variaciones evidentes de las adenopatías periesofágicas. Tráquea y bronquios principales se ven permeables. Al igual que en estudio previo son visibles múltiples nódulos pulmonares, sin cambios en tamaño ni morfología. No han aparecido nuevas lesiones.
Impresión diagnóstica: Control de neoplasia esofágica diseminada. Estudio comparativo.